Informe de TC de tórax
Hallazgos: Árbol traqueo-bronquial principal permeable. Pulmones adecuadamente insuflados. Se identifica un foco de condensación parenquimatosa del segmento medial del lóbulo medio. No se observan otras imágenes de condensación ni nódulos mayores de 4 mm. Superficies pleurales y pericardio sin alteraciones. Corazón de tamaño normal. Grandes vasos mediastínicos de trayecto y calibre normales. No se observan linfonodos mediastínicos aumentados de tamaño. Esqueleto torácico sin lesiones. Tiroides aumentada de tamaño a expensas de su lóbulo izquierdo predominantemente que se sugiere estudiar con ultrasonido posteriormente.
Impresión diagnóstica: Hallazgos compatibles con neumonía del segmento medial del lóbulo medio.